DESCRIPCIÓN DE HALLAZGOS:
Vía aérea principal permeable. No se observa focos de condensación. El nódulo pulmonar en el segmento posterior del lóbulo superior derecho no ha variado significativamente de tamaño. No han aparecido nuevos nódulos. Bandas atelectásicas en los lóbulos inferiores y lóbulo medio. No se observa derrame pleural. Grandes vasos mediastínicos de calibre y trayecto conservados. Corazón de tamaño normal. Linfonodos mediastínicos de tamaño normal.

IMPRESIÓN DIAGNÓSTICA:
Pequeño nódulo pulmonar derecho sin cambios significativos..